Informe de TC de tórax

Hallazgos:
Cámaras cardiacas de tamaño conservado. Pequeñas calcificaciones en el territorio de la arteria coronaria izquierda. No se observan trombos intracavitarios. Aorta de calibre normal, permeable, con la caja ateroma calcificadas y una placa no calcificada de superficie irregular en el arco inferior. Venas cava superior y subclavias permeables, la subclavia izquierda discretamente dilatada. Vena yugular interna izquierda disminuida de calibre, mide 3,8 mm. La vena braquiocefálica izquierda también impresiona disminuida de calibre, mide en el tercio medio el diámetro del catéter, 8 mm. Vena braquiocefálica derecha permeable y de calibre normal. Escasas colaterales venosas pequeñas en la pared torácica izquierda y brazo izquierdo. Vena yugular interna derecha permeable y de calibre normal. No se observa colaterales mediastínicas. Vena superficial del brazo izquierdo tributaria de la vena subclavia dilatada hasta 5,5 mm, posiblemente en relación a fístula de la extremidad superior. Leve dilatación de la vena mamaria interna derecha hasta 4 mm. Arteria pulmonar permeable y de calibre normal, sin trombos en sus ramas principales. Árbol traqueo-bronquial principal permeable. Discreta dilatación bronquial cilíndrica difusa. Pulmones sin imágenes de condensación ni nódulos de aspecto sospechoso. Nódulo calcificado de 5 mm en el LM, benigno. Atelectasia subsegmentaria anterior del LSD y atelectasia parcial del lóbulo medio. No se identifica derrame pleural, neumotórax, ni derrame pericárdico. No se observa linfonodos aumentados de tamaño. Linfonodo subcarinal calcificado. Esqueleto torácico sin lesiones de aspecto agresivo. Cambios degenerativos de la columna cervical baja, con disminución de altura de C6, estrechamiento del espacio discal C6-C7 y erosiones de las plataformas intervertebrales. Catéter venoso doble lumen yugular izquierdo con extremo distal en aurícula derecha.

Impresión diagnóstica:
Signos de trombosis venosa crónica yugular interna y braquiocefálica izquierda, según lo descrito. Algunas bronquiectasias bilaterales. Atelectasia parcial del lóbulo medio. Ateromatosis aortocoronaria. Cambios degenerativos en columna cervical baja.